Tomografía computada de tórax

Hallazgos:
Tráquea y bronquios principales permeables. Pulmones adecuadamente insuflados, sin imágenes de condensación. Tenues opacidades centrolobulillares en lóbulos superiores. El nódulo en vidrio esmerilado (imagen 94) en la língula no ha aumentado de tamaño, sin embargo se observa más denso, lo que puede indicar crecimiento interno. Mide aproximadamente 6 mm de diámetro (promedio de sus ejes). Superficies pleurales y pericardio sin alteraciones. Corazón de tamaño normal. Grandes vasos mediastínicos de trayecto y calibre normales. No se observan linfonodos mediastínicos aumentados de tamaño. Esqueleto torácico sin lesiones.

Impresión:
Nódulo subsolido de naturaleza indeterminada. Se sugiere mantener en control por el aumento de la densidad que ha experimentado.